Informe de TC de tórax
Hallazgos: Tráquea y bronquios principales permeables. No se observa focos de condensación en el parénquima pulmonar. Bandas atelectásicas en base pulmonar derecha. No se observa derrame pleural ni derrame pericárdico. Corazón de tamaño normal. Aorta de calibre normal. No se observa linfonodos mediastínicos mayores de 10 mm. de diámetro. En el extremo proximal de la clavícula izquierda se identifica una lesión lítica que provoca disrupción de la cortical, que no impresiona afectar el espacio articular vecino y que mide 15 mm. de diámetro asociada a una masa de partes blandas que compromete el músculo pectoral mayor con un diámetro aproximado de 58 x 30 mm. de diámetro.
Impresión: Lesión lítica del extremo proximal de la clavícula izquierda de aspecto agresivo, no visible en examen de septiembre de 2010 y que pudiera corresponder entre otras posibilidades a un proceso infeccioso a este nivel. Sería de utilidad el complemento con estudio contrastado o ultrasonido de pared torácica.